Tomografía computada de tórax

Hallazgos:
Se obtiene una adecuada opacificación de la arteria pulmonar y sus ramas, no se observan imágenes endoluminales sugerentes de trombosis. Tronco de arteria pulmonar de calibre normal (2,1 cms) Árbol tráqueo-bronquial principal permeable. Grandes vasos mediastínicos de trayecto y calibre normal. Pulmones con leve enfisema centrolobulillar en lóbulos superiores. Bandas atelectásicas en ambas bases pulmonares. Se observan dos tubos de drenaje en hemitórax izquierdo uno con extremo distal en vértice pulmonar y otro con extremo distal en base pulmonar posterior en relación a leve derrame pleural. No se observa linfonodos mediastínicos aumentados de tamaño. Fractura de séptimo arco costal posterior. Enfisema partes blandas pared torácica izquierda en relacion a ingreso de tubos de drenaje. Corazón de tamaño normal. No se observa derrame pericárdico.

Impresión:
Examen negativo para TEP. Leve derrame pleural y neumotórax laminar izquierdos. Fractura costal izquierda.